TC de tórax

Hallazgos:
Examen técnicamente adecuado, con buena opacificación de la arteria pulmonar y sus ramas. No se observa defectos de llene en el árbol arterial pulmonar compatibles con trombos. Aumento de calibre del tronco de la arteria pulmonar mide 33 mm de diámetro, sin cambios significativos. Cámaras cardíacas aumentadas de tamaño a expensas de las cavidades derechas. Pericardio fino, sin derrame. Resto de los grandes vasos mediastínicos de trayecto y calibre conservado. Algunas placas de ateroma parcialmente calcificadas aórticas y placas hipodensas de superficies irregular. No se observa linfonodos mediastínicos aumentados de tamaño. Superficies pleurales sin alteraciones. No se observa derrame pleural. Árbol tráqueo-bronquial principal permeable. Opacidades reticulares bilaterales de distribución periférica asociado a bronquiectasias y bronquiolectasias por tracción, con gradiente ápico- basal y algunas opacidades en vidrio esmerilado, con estabilidad del compromiso. No se observa panalización. Patrón de atenuación en mosaico pulmonar bilateral, también presente en examen previo. Opacidades nodulares descritas previamente han presentado disminución de su tamaño, una ubicada en el segmento lateral del lóbulo medio (imagen 111) y la otra ubicada en el segmento basal lateral del lóbulo inferior izquierdo (imagen 216). Esqueleto torácico sin lesiones traumáticas ni infiltrativas evidentes. Pequeña hernia hiatal por deslizamiento. Nódulo esplénico calcificado, posiblemente granuloma.

Impresión:
Examen sin evidencias de tromboembolismo pulmonar. Enfermedad pulmonar difusa con elementos de fibrosis con patrón de posible de UIP, estable. Signos de hipertensión pulmonar. Ateromatosis aórtica. Pequeña hernia hiatal.